Informe de TC de tórax

Hallazgos:
Tráquea y bronquios fuente permeables, con escasas secreciones traqueales. En control actual se observa el bronquio interlobar permeable en su origen y menor oclusión de algunos segmentos del lóbulo inferior izquierdo. Persiste sin cambios significativos el foco de relleno alveolar heterogéneo asociado a vidrio esmerilado que compromete el lóbulo inferior izquierdo con extensión hacia el segmento apicoposterior de lóbulo superior izquierdo y la língula. Aumento de las opacidades en banda de aspecto atelectásico en lóbulo superior izquierdo, língula, lóbulo medio y lóbulo inferior derecho. Leve a moderado derrame pleural izquierdo con densidad de agua, que ha disminuido discretamente respecto al estudio previo. Derrame laminar derecho, sin variación significativa. Leve derrame pericárdico, menor respecto al estudio previo. Nódulo sólido en segmento basal anterior del lóbulo inferior derecho, sin cambios. No han aparecido nuevos nódulos. Corazón de tamaño normal. Grandes vasos mediastínicos de trayecto y calibre normal. El tronco de la arteria pulmonar mide 27 mm. Ateromatosis calcificada aórtica. Persisten las adenopatías mediastínicas, la mayor una paratraqueal inferior izquierda de 11 mm. Adenopatías axilares izquierdas sin variaciones. Se ha retirado catéter subclavio derecho. Se ha instalado un catéter venoso subclavio izquierdo con extremo distal en vena cava superior. Resto sin cambios.

Impresión:
Extensa condensación del lóbulo inferior izquierdo no ha presentado variaciones significativas. Considerar próximo control con uso de contraste. Discreta disminución del derrame pleural izquierdo. Leve derrame pericárdico, de menor cuantía. Adenopatías mediastínicas, sin cambios Resto sin nuevos hallazgos.